Tomografía computada de tórax

Hallazgos:
Tráquea y bronquios permeables, de calibre conservado. En el parénquima pulmonar no se observan foco de condensación ni nódulos. Leves opacidades hipoventilatorias basales posteriores izquierdas. Grandes vasos de calibre normal. Calcificaciones parietales aórticas. Corazón de tamaño normal. Linfonodos mediastínicos sin alteraciones.

Impresión:
Examen sin hallazgos significativos.